Tomografía computada de tórax

Hallazgos:
Vía aérea principal permeable, con algunas secreciones en el lumen de la tráquea y vía aérea distal. Tubo traqueal con extremo a 41 mm de la carina. Focos de condensación bilaterales de distribución en parche y predominio peribroncovascular. Derrame pleural laminar derecho. No se observa neumotórax. Grandes vasos mediastínicos de calibre conservado. Corazón levemente aumentado de tamaño. Linfonodos mediastínicos e hiliares derechos aumentados de tamaño, miden hasta 11 mm en la región paratraqueal superior derecha. Numerosas estructuras vasculares aumentadas de calibre y tortuosas en relación con el esófago distal, compatible con várices. Catéter venoso central derecho con extremo en aurícula derecha. Sonda enteral con extremo infradiafragmático.

Impresión:
Hallazgos compatibles con neumonia multifocal.